Informe de TC de tórax

Hallazgos:
Árbol traqueo-bronquial principal permeable, con mínimo contenido denso de aspecto filante, compatible con secreciones mucosas. Pulmones adecuadamente insuflados, sin imágenes de condensación. Leve disminución de tamaño de nódulos pulmonares bilaterales, por ejemplo el nódulo descrito en segmento basal posterior derecho que antes media 20 mm, actualmente mide 18 mm. No han aparecido nuevos nódulos pulmonares. Superficies pleurales y pericardio sin alteraciones. Corazón de tamaño normal. Grandes vasos mediastínicos de trayecto y calibre normales. El tronco de la arteria pulmonar mide 24mm No se observan linfonodos mediastínicos aumentados de tamaño. Reservorio de quimioterapia en región pectoral superior izquierda con extremo de catéter en tronco venoso izquierdo. No se observa lesiones óseas sospechosas.

Impresión diagnóstica:
Control de Ca de colon en tratamiento, con discreta disminución de tamaño de implantes pulmonares y de linfonodo supraclavicular izquierdo